HALLAZGOS:
Examen limitado por artefacto de movimiento respiratorio. Vía aérea principal permeable. Divertículo traqueal posterolateral derecho. Algunas secreciones en el lumen de la tráquea. Foco de relleno alveolar nodular periférico en el segmento anterior del lóbulo superior derecho. Atelectasia parcial del lóbulo inferior derecho y atelectasias subsegmentarias basales izquierdas. Pequeño quiste pulmonar aislado en el lóbulo medio, inespecífico. Leve derrame pleural derecho y laminar a izquierda. Grandes vasos mediastínicos permeables. Catéter yugular derecho con extremo distal en vena cava superior. Corazón de tamaño conservado, no se observa derrame pericárdico. Adenopatías mediastínicas paratraqueales inferiores bilaterales, paraaórticas y subcarinales de hasta 12 mm. Pequeños nódulos hipodensos tiroideos. Várices periesofágicas. Sonda enteral con extremo distal en estómago. No se observa lesiones óseas destructivas o traumáticas.

IMPRESIÓN:
Leve derrame pleural derecho y derrame laminar a izquierda. Pequeño foco de relleno alveolar del lóbulo superior derecho. Atelectasia parcial del lóbulo inferior derecho. Adenopatías mediastínicas. Varices esofágicas. Pequeños nódulos tiroideos.